Hallazgos:
Vía aérea central permeable. No se observa imágenes de condensación. Imagen quística de 8 mm en el segmento basal posterior del lóbulo inferior izquierdo de naturaleza indeterminada, sin cambios. No se observa derrame pleural ni neumotórax. Grandes vasos mediastínicos de trayecto y calibre normales. Corazón de tamaño normal. Linfonodos mediastínicos de tamaño normal. Catéter venoso subclavio izquierdo con extremo en tronco venoso braquiocefálico izquierdo. Pequeño nódulo hipodenso tiroídeo izquierdo.

Impresión:
Imagen quística pulmonar izquierda sin variaciones. Pequeño nódulo tiroídeo izquierdo.